Descripción de hallazgos:
Árbol traqueo-bronquial principal permeable. No se observan imágenes de condensación. Pequeño nódulo de 4 mm en segmento apicoposterior del lóbulo superior izquierdo (imagen 99), sin cambios. Nódulo calcificado en segmento basal posterior del lóbulo inferior izquierdo, benigno, sin cambios. Atelectasias lineales en base izquierda en lóbulo medio, sin cambios. Superficies pleurales y pericardio sin alteraciones. Corazón de tamaño normal. Grandes vasos mediastínicos de calibre trayecto normales. No se observan linfonodos mediastínicos ni hiliares aumentadas tamaño. No se observa lesión ósea traumática ni destructivas. HALLAZGOS: Nódulo pulmonar en lóbulo inferior izquierdo, de naturaleza benigna (sin cambios último dos años).